TC de tórax

Descripción de hallazgos:
Examen con adecuada opacificación de la arteria pulmonar y sus ramas. Presenta algunas limitaciones secundarias a artefactos de movimiento. Defectos de llenes de ubicación central en las arteria segmentarias anterior del lóbulo superior derecho, lateral y medial del lóbulo medio, y para los segmentos basales del lóbulo inferior derecho. Se observan defectos de llene en las arterias para los segmentos basales de ambos lóbulos inferiores de aspecto crónico . Tronco de la arteria pulmonar de 27 mm de diámetro. Cámaras cardiacas de tamaño conservado, con relación VD/VI < 1. Como variante anatómica se observa la arteria subclavia derecha naciendo luego del origen de la arteria subclavia izquierda y cruzando la línea media detrás de la tráquea y el esófago. Resto de grandes vasos mediastínicos sin alteraciones. Ateromatosis cálcica coronaria. No se observan linfonodos mediastínicos aumentados de tamaño. Leve derrame pleural derecho con atelectasia parcial pasiva de los segmentos basales posteriores del lóbulo inferior ipsilateral. Árbol traqueo-bronquial principal permeable. Esqueleto torácico sin lesiones traumáticas ni infiltrativas evidentes.

Impresión diagnóstica:
Tromboembolismo pulmonar multisegmentario bilateral, sin signos de sobrecarga ventricular. Leve derrame pleural derecho con atelectasia pasiva de los segmentos basales posteriores adyacentes. Ateromatosis coronaria.